Tomografía computada de tórax
Hallazgos: Examen técnicamente adecuado, con buena opacificación de la arteria pulmonar y sus ramas. No se observan defectos de llene en el árbol arterial pulmonar compatibles con trombos. No hay dilatación del tronco de la arteria pulmonar, que mide 29 mm de diámetro. Ateromatosis calcificada aórtica, troncos supraaórticos coronarias y plano valvular aórtico Cámaras cardiacas de tamaño conservado, con relación VD/VI < 1. No se identifican adenopatías mediastínicas Leve derrame pleural bilateral. Moderado derrame pericárdico Árbol traqueo-bronquial principal permeable.Ocupación luminal por contenido espeso, en el bronquio del segmento superior de lóbulo inferior izquierdo. Atelectasias segmentarias y subsegmentarias bibasales. Opacidades bibasales en vidrio esmerilado, en contexto de imágenes en espiración. No se observan focos de condensación ni nódulos pulmonares de aspecto sospechoso. No significa lesiones óseas destructivas. Alambres de cerclaje de esternotomía.
Impresión: Examen sin evidencias de tromboembolismo pulmonar ni signos de hemorragia activa. Moderado derrame pericárdico. Leve derrame pleural bilateral.